HALLAZGOS:
Vía aérea principal permeable. Cánula de traqueostomía bien posicionada. Engrosamiento difuso de las paredes bronquiales, especialmente del tercio medio de la tráquea. No se observa focos de condensación. Se han resuelto las opacidades en vidrio esmerilado y de relleno alveolar descritas en examen previo. Opacidades lineales e irregulares pulmonares bilaterales periféricas de predominio en los lóbulos inferiores, con escasas bronquiolectasias por tracción, sin panalización, con micronódulos calcificados en el lóbulo inferior izquierdo. Opacidad pulmonar alargada de 21 mm de en el segmento apicoposterior de lóbulo superior izquierdo, en contacto con la cisura mayor (imagen 114), de mayor tamaño que en examen previo (6 mm). Engrosamiento pleuropulmonar anterior en los lóbulos superiores. Nódulo completamente calcificado, benigno, en el segmento anterior del lóbulo superior derecho. No se observa nódulos mayores de 5 mm. Imágenes aisladas enfisema centrolobulillar. Superficies pleurales y pericardio sin alteraciones. Corazón de tamaño normal. Aorta y vasos coronarios con placas calcificadas. Leve dilatación aneurismática sacular del arco aórtico. Se observa contraste de la circulación venosa del hemitórax derecho, posiblemente debido a inyección a través del reservorio de quimioterapia. No se observa linfonodos mediastìnicos aumentados de tamaño. Esqueleto torácico sin lesiones líticas ni infiltrativas evidentes. Reservorio de quimioterapia en hemitórax derecho, con extremo distal de catéter proyectado en vena cava superior, sin cambios respecto a estudio previo. Pequeña hernia hiatal por deslizamiento.

IMPRESIÓN:
Opacidad pulmonar focal del lóbulo superior izquierdo, inespecífica, de mayor tamaño que en examen previo. Resolución de los focos de vidrio esmerilado pulmonares bilaterales. Signos de enfermedad pulmonar difusa, sin caracteres de especificidad. Mínimo enfisema pulmonar. Ateromatosis aortocoronaria. Cambios de aspecto post actínico pulmonares en lóbulos superiores.